TC de tórax

Descripción de hallazgos:
Examen técnicamente adecuado, con buena opacificación de la arteria pulmonar y sus ramas. Tronco de la arteria pulmonar de 20 mm de diámetro. Cámaras cardiacas de tamaño conservado, con relación VD/VI < 1. En el hilio derecho, se identifica una amputación de la arteria pulmonar inmediatamente posterior al nacimiento de la rama para el lóbulo superior, por la interposición de una masa espiculada que realza en adquisición tardía, que mide 38 x 23 mm en sus diámetros axiales, sin cambios significativos respecto a estudio previo, que determina la compresión de los bronquios adyacentes, sin obstruirlos, y falta de opacificación de las venas pulmonares inferiores. Todos estos hallazgos han producido una disminución global del volumen pulmonar derecho, con atelectasias subsegmentarias del lóbulo inferior. Han desaparecidos focos de condensación subpleurales del lóbulo inferior derecho, ¿infartos? Árbol traqueo-bronquial principal permeable. Pericardio sin alteraciones. Corazón de tamaño normal. Resto de grandes vasos mediastínicos de trayecto y calibre normales. Circulación colateral basal por arterias bronquiales. No se observan linfonodos mediastínicos aumentados de tamaño. No se observa lesiones óseas destructivas.

Impresión:
Lesión sólida oclusiva de aspecto neoplásico de la arteria para el lóbulo medio y lóbulo inferior derecho.